TC DE TÓRAX

HALLAZGOS:
Vía aérea central permeable. No se observa focos de condensación. Pequeños nódulos pulmonares bilaterales que muestran leve crecimiento respecto al estudio previo. El nódulo ubicado en língula (imagen 181) medía 5 mm y ahora mide 7 mm, el basal lateral del LII (imagen 232) creció de 4 a 6 mm, mientras que el del segmento apical del LSD (imagen 55) mide actualmente 6 mm (previo 5 mm) y el del segmento posterior del LSD (imagen 117) mide 5 mm (previo 4 mm). Resto de los nódulos sin cambios. No han aparecido nuevos nódulos. Superficies pleurales y pericardio sin alteraciones. Corazón de tamaño normal. Secuelas de trombosis conocidas en la vena braquiocefálica derecha sin cambios. Restantes vasos mediastínicos de trayecto y calibre conservado. Ateromatosis cálcica en aorta, vasos coronarios y supraaórticos. No se observa adenopatías mediastínicas, hiliares ni axilares. Tampoco se identifica lesiones óseas destructivas. Reservorio de quimioterapia en región pectoral derecha, con extremo distal del catéter en la unión cavo-atrial. Deformidad de las partes blandas de la región pectoral derecha de aspecto secuelar, sin cambios.

IMPRESIÓN:
Nódulos pulmonares bilaterales, varios de ellos de leve mayor tamaño. Resto sin cambios significativos.